Informe de TC de tórax

Hallazgos:
Árbol tráqueo-bronquial principal permeable. Pequeños tapones mucosos en bronquios subsegmentarios Grandes vasos mediastínicos de trayecto y calibre normal. Pulmones bien insuflados, sin imágenes de condensación. No se observa nódulos pulmonares sospechosos. No se observa derrame pleural. Linfonodo mediastínico paratraqueal superior derecho, de 13 mm en el eje menor. Corazón de tamaño normal. Leves cambios degenerativos de columna dorsal. No se observan lesiones óseas de aspecto agresivo.

Impresión:
Linfonodo paratraqueal derecho discretamente aumentado de tamaño.